Informe de TC de tórax
Hallazgos: Árbol traqueobronquial principal permeable. Engrosamiento parietal bronquial bilateral. Bronquiectasias varicosas en lóbulos inferiores y superiores, mayor a derecha, con escasas imágenes de impactación mucosa. No se identifica focos de condensación ni derrame pleural. Nódulo sólido de 5 mm en el segmento basal posterior del lóbulo inferior izquierdo. Opacidad nodular en vidrio esmerilado de 10 mm ubicado en el segmento ápico-posterior del lóbulo superior izquierdo. Fenómenos atelectásicos bibasales. Superficies pleurales y pericárdicas sin alteraciones. Corazón de tamaño normal. Grandes vasos mediastínicos de tamaño y trayecto conservados. Aorta ascendente de tamaño límite superior, mide 39 mm. Presenta calcificaciones marginales en el arco aórtico y aorta abdominal. Glándula tiroides aumentada de tamaño. Esqueleto óseo sin lesiones destructivas.
Impresión diagnóstica: Opacidad nodular en vidrio esmerilado en lóbulo superior izquierdo de naturaleza indeterminada. Se sugiere controlar en 3 meses. Bronquiectasias bilaterales. Nódulo sólido en lóbulo inferior izquierdo de naturaleza indeterminada. Ateromatosis aórtica. Bocio difuso.